TOMOGRAFÍA COMPUTADA DE TÓRAX

HALLAZGOS:
Árbol traqueo-bronquial principal permeable. Pulmones adecuadamente insuflados, sin imágenes de condensación ni nódulos. Superficies pleurales y pericardio sin alteraciones. Corazón de tamaño normal. Grandes vasos mediastínicos de trayecto normal. El tronco de la arteria pulmonar mide 29mm de diámetro. No se observan linfonodos mediastínicos aumentados de tamaño, aumento de la atenuación del tejido adiposo ni colecciones. Esqueleto torácico sin lesiones de aspecto agresivo.

IMPRESIÓN:
Examen sin hallazgos patológicos.